HALLAZGOS:
Árbol tráqueo bronquial principal permeable. No observo focos de condensación ni nódulos sospechosos. Adherencias pleurales en relación al seno costofrénico derecho, sin cambios significativos. No observo derrame pleural. Corazón de tamaño normal. Pericardio sin alteraciones. Grandes vasos mediastínicos de calibre y trayecto normales. No observo linfonodos mediastínicos aumentados de tamaño. Esqueleto torácico sin lesiones traumáticas ni infiltrativas evidentes.

IMPRESIÓN:
Examen sin evidencias de diseminación torácica.